Informe de TC de tórax
Hallazgos: Árbol traqueo-bronquial principal permeable. No se observan imágenes de condensación pulmonar. Persiste un nódulo calcificado de 3 mm en el segmento apical del lóbulo superior derecho. Nuevo nódulo sólido de 6 mm (imagen 83) en el segmento apical de lóbulo superior derecho, no presente en el estudio previo. Superficies pleurales y pericardio sin alteraciones. Corazón de tamaño normal. Cambios postquirúrgicos de cirugía de revascularización miocárdica. Grandes vasos mediastínicos de calibre y trayecto conservado. Escasos calcificaciones parietales del arco aórtico. Linfonodo prominente calcificado paratraqueal bajo derecho. No se observan adenopatías mediastínicas. Glándula tiroides aumentada de tamaño. Con nódulo en lóbulo tiroideo derecho. Suturas de esternotomía continuos. Cambios degenerativos de columna dorsolumbar. No se observan lesiones óseas infiltrativas evidentes.
Impresión: Nuevo nódulo de 6 mm en lóbulo superior derecho, indeterminado. Nódulo tiroideo derecho.